Hallazgos: Tráquea y bronquios permeables, de calibre conservado. Ha disminuido el derrame pleural izquierdo al comparar con estudio previo. Actualmente se observa un derrame pleural leve basal con leve atelectasia en relación al derrame. Bandas lineales de aspecto atelectásico subsegmentario basal derecho. En el lóbulo superior derecho se visualiza un pequeño nódulo, de aspecto residual, que estaba presente en estudios previos. Dilatación bronquial focal en el segmento posterior del lóbulo superior derecho sin variaciones. Corazón y grandes vasos sin cambios. No se observan adenopatías mediastínicas.
Impresión: Disminución del derrame pleural izquierdo. Pequeño nódulo pulmonar derecho sin cambios al comparar con estudio previo.